Descripción de hallazgos: Examen técnicamente adecuado, con buena opacificación de la arteria pulmonar y sus ramas. No se observan defectos de llene en el árbol arterial pulmonar compatible con trombos. Tronco arteria pulmonar de 26 mm de diámetro. Cámaras cardíacas de tamaño conservado, con relación VD/VI < 1. Ateromatosis coronaria. Dilatación del segmento proximal de la aorta ascendente, mide 41 mm de diámetro. El resto de los grandes vasos mediastínicos de trayecto y calibre normales. No se observan linfonodos mediastínicos mayores a 10 mm. Superficies pleurales y pericardio sin alteraciones. Árbol traqueo-bronquial principal permeable. Leve enfisema paraseptal y centrolobulillar bilateral, de predominio en lóbulos superiores. Extensas opacidades en vidrio esmerilado de distribución periférica y peribroncovascular, que comprometen todo los lóbulos pulmonares. También se identifican focos de condensación hacia los segmentos posteriores y de predominio en ambos lóbulos inferiores. Leve espondilosis dorsal. Esqueleto torácico sin lesiones traumáticas ni de aspecto agresivo. Disminución de la densidad hepática en forma difusa.
Impresión diagnóstica: Examen sin evidencia de tromboembolismo pulmonar. Hallazgos altamente sugerentes de neumonía por COVID-19. Leve enfisema paraseptal y centrolobulillar bilateral. Ateromatosis coronaria. Leve dilatación del segmento proximal de la aorta ascendente. Leve espondilosis dorsal. Esteatosis hepática.